TC DE TÓRAX
HALLAZGOS: Tráquea y bronquios principales de calibre conservado y permeable. Arco aórtico, tronco de arteria pulmonar y vasos supraaórticos de calibre conservado y permeables. Cavidades cardiacas sin alteraciones. No se observa derrame pericárdico. No se observan adenopatías mediastínicas. Parénquima pulmonar de adecuada transparencia. En el segmento basal posterior derecho se observa un nódulo de 9 mm, cavitado. Nódulo de 3 mm y 4 mm en el segmento basal posterior y basal lateral del LID respectivamente. Nódulo de 3 mm en el segmento apicosposterior del LSI. No se observa derrame pleural ni neumotórax. Cambios degenerativos de columna dorsal multisegmentaria.
IMPRESIÓN: Nódulo cavitado, lóbulo inferior derecho que pudiera corresponder a un implante secundario. Nódulos pulmonares de naturaleza indeterminada .